HALLAZGOS:
Árbol traqueo bronquial principal permeable. Pequeños nódulos menores a 3 mm bilaterales, sin cambios respecto a estudios previos, benignos. No se observa focos de condensación. Superficies pleurales y pericardio sin alteraciones. Corazón de tamaño normal. Grandes vasos mediastínicos de calibre y trayecto conservados. No se observan linfonodos hiliares ni mediastínicos mayores a 10 mm. Esqueleto torácico sin lesiones destructivas. Pequeño foco de enostosis esternal. Nódulo tiroideo en el istmo de 10 mm.

IMPRESIÓN:
Examen sin evidencias de diseminación torácica de primario conocido. Pequeño nódulo tiroideo.